TC DE TÓRAX

HALLAZGOS:
Vía aérea principal permeable, con secreciones en la tráquea y bronquios fuentes. Engrosamiento bronquial difuso. Escasas bronquiolectasias en el lóbulo superior derecho. No se observa focos de condensación. Engrosamientos pleuroparenquimatosos apicales bilaterales de aspecto residual. No se identifica nódulos sospechosos. Pequeño nódulo de 3 mm en el segmento anterior del lóbulo superior izquierdo (imagen 158). Pequeños nódulos calcificados bilaterales, benignos. Enfisema pulmonar paraseptal leve, con algunas bulas en el lóbulo medio, de hasta 40 mm. Grandes vasos mediastínicos de calibre conservado. Placas de ateroma calcificadas parietales aórticas. Corazón de tamaño normal, no se observa derrame pericárdico. Calcificaciones en arterias coronarias. Marcapasos en hemitórax anterior izquierdo, con extremos de electrodos en la aurícula derecha y ventrículo derechos. No se observa adenopatías ni derrame pleural. No se identifica lesiones óseas destructivas.

IMPRESIÓN:
Leve enfisema pulmonar. Ateromatosis aortocoronaria.